INFORME DE TC DE TÓRAX
HALLAZGOS: Vía aérea principal permeable, algunas secreciones en el lumen de la tráquea y bronquio fuente derecho. Tubo traqueal con extremo distal en el segmento proximal del bronquio fuente derecho. La lesión traqueal conocida posterolateral derecha ha mejorado significativamente, ahora corresponde a pequeña deformidad sacular de la pared de 4 mm de profundidad y 5 mm respecto del perímetro de la circunferencia traqueal. No es posible determinar con certeza su extensión craneocaudal. Neumotórax derecho leve y laminar izquierdo. Derrame pleural izquierdo laminar. No se observa neumomediastino. La insuflación pulmonar ha mejorado significativamente también, se observa algunos focos de condensación y vidrio esmerilado periféricos bilaterales, que predominan en lóbulo medio y lóbulos inferiores. Tubos pleurales sin cambios significativos de posición. Aisladas burbujas de gas en la pared toracoabdominal. Leve retroneumoperitoneo. Se ha retirado el catéter central izquierdo. Resto del examen sin cambios significativos.